TC DE TÓRAX

ANTECEDENTES:
Control de nódulo pulmonar. Se compara con tomografía de octubre de 1016.

DESCRIPCIÓN DE HALLAZGOS:
Tráquea y bronquios permeables. En el lóbulo medio persiste la opacidad nodular de 9 mm, sin cambios significativos. Persisten signos de enfermedad pulmonar intersticial caracterizado por retículo, vidrio esmerilado periférico y algunas bronquiectasias por tracción. Foco de condensación en la base del lóbulo medio adyacente a superficie diafragmática que no estaba presente en estudio anterior, sus contornos son algo lobulados, mide 23 mm de diámetro. Superficies pleurales sin engrosamientos o derrame. Aorta torácica y arteria pulmonar de calibre conservado. Placas de ateroma la pared aórtica y arterias coronarias. Corazón de tamaño normal. No se observan adenopatías mediastínicas o evidentes adenopatías hiliares. Estructura ósea sin lesiones destructivas o infiltrativas.

IMPRESIÓN:
Nódulo pulmonar del lóbulo medio sin cambios significativos. Foco de condensación en el lóbulo medio adyacente a la superficie diafragmática, de naturaleza no precisada. Podría corresponder a un compromiso infeccioso, un TEP o eventualmente una lesión neoplásica. Signos de enfermedad pulmonar intersticial inicial. Aterosclerosis aórtica y coronaria. Se sugiere controlar en 4 - 6 semanas.